Hallazgos: Examen técnicamente adecuado, con buena opacificación de la arteria pulmonar y sus ramas. No se observan defectos de llene en el árbol arterial pulmonar compatibles con trombos. Tronco de la arteria pulmonar de 23 mm de diámetro. Cardiomegalia global con relación VD/VI < 1. Grandes vasos mediastínicos sin alteraciones. Ateromatosis del arco aórtico, de vasos supraaórticos y arterias coronarias. Linfonodos su aórticos de hasta 11 mm. Moderado derrame pleural bilateral con densidad líquida, sin signos de loculación. Pericardio sin alteraciones. Árbol traqueo-bronquial principal permeable. No se observan imágenes de condensación ni nódulos mayores de 6 mm. Atelectasias pasivas de los segmentos basales de ambos lóbulos inferiores. Esqueleto torácico sin lesiones de aspecto agresivas. Espondilosis dorsal.
Impresión diagnóstica: Examen negativo para tromboembolismo pulmonar. Moderado derrame pleural bilateral que determina atelectasias pasivas de los segmentos basales de ambos lóbulos inferiores. Cardiomegalia global. Ateromatosis aortocoronaria.